Tomografía computada de tórax
Hallazgos: Árbol traqueo-bronquial principal permeable. No se observan imágenes de condensación. Bandas atelectásicas subsegmentarias en lóbulo inferior izquierdo. Nódulo sólido, de bordes bien definidos, de 5 mm en el segmento basal posterior del lóbulo inferior derecho con un componente de mayor densidad en su interior de 3 mm. Superficies pleurales y pericardio sin alteraciones. Corazón de tamaño normal. Grandes vasos mediastínicos de calibre y trayecto conservado. El tronco de la arteria pulmonar mide 22 mm. Placas ateromatosas calcificadas del arco aórtico y arterias coronarias. Adenopatías mediastínicas, hiliar derecha, subcarinal, paratraqueal inferior derecha y subaórtica hiliar izquierda, la de mayor tamaño de 16 mm de diámetro menor y algunos linfonodos del espacio paratraqueal superior derecho y paraaórticos. Linfonodos cervicales inferiores, paracardiacos y retrocrural aumentados de tamaño. No se observan lesiones destructivas del esqueleto torácico.
Impresión diagnóstica: Adenopatías hiliares y mediastínicas que pueden ser secundarias a un síndrome linfoproliferativo. En el diagnóstico diferencial podría mencionarse una sarcoidosis. Nódulo pulmonar del lóbulo inferior derecho, de aspecto indeterminado.